Tomografía computada de tórax
ANTECEDENTES: Shock séptico Obs foco pulmonar / Antecedente C. difficile tratada inicio agosto. Se compara con estudio reciente del 18-07-2016. ANTECEDENTES: Árbol traqueobronquial principal permeable, con engrosamiento bronquial. Han aumentado los focos de relleno alveolar periféricos, que comprometen língula y actualmente ambas bases pulmonares. Discreta disminución de las opacidades en vidrio esmerilado difuso, persistiendo el engrosamiento septal predominantemente en lóbulos superiores, como signos de congestión. Opacidades reticulares finas de predominio periférico y bronquiectasias por tracción, sin cambios. Pericardio sin alteraciones. No se observa derrame pleural. Corazón aumentado de tamaño. Persisten los numerosos linfonodos mediastínicos, sin cambios significativos. El de mayor tamaño, paratraqueal inferior derecho, mide 11 mm. Catéter yugular derecho con extremo distal en vena cava superior. Secuelas traumáticas en arcos costales anteriores derechos.
Impresión: Aumento de los focos de relleno alveolar con respecto a examen previo. Persisten algunos signos de edema pulmonar. Resto sin cambios significativos.